Descripción de hallazgos: Cambios quirúrgicos en la región tiroidea, la cual se encuentra ocupada con líquido y gas. No se observan una colección definida a este nivel. Se observa un catéter de drenaje que ingresa por el lado izquierdo la región cervical y se dirige hasta el mediastino prevascular. En el mediastino anterior se observa una colección líquida de 3,3 x 1,6 cm, sin límites precisos y otra lateralizada a izquierda de 3 x 2,2 cm, esta última con tenue halo de captación de contraste. Grandes vasos de trayecto y calibre normal. No se observan signos de trombosis. Corazón de tamaño normal. No se observan adenopatías de mediastínicas. Escasa cantidad de gas peritraqueal y en el mediastino secundario a la cirugía. Traquea y bronquios permeables. Leve disminución del calibre de la tráquea en la región subglótica. No se observan focos de condensación. Bandas atelectásicas posteriores bilaterales. Derrame pleural marginal bilateral.
Impresión: Cambios quirúrgicos en la región cervical. Colección líquidas en el mediastino anterior según lo descrito. Sugiere controlar según evolución.